Informe de TC de tórax

Descripción de hallazgos:
Aorta torácica de calibre y trayecto conservados en todos sus segmentos. Placas ateromatosas parcialmente calcificadas del arco aórtico y origen de los troncos supraaórticos. Medidas de la aorta: Segmento Medida (mm) Anillo valvular aórtico 25 x 19 Porción sinusal 32 x 29 x 31 Unión sino-tubular 26 x 26 Aorta ascendente proximal 32 x 30 Aorta ascendente distal 26 Arco aórtico transverso 25 Arco aórtico distal 26 Istmo 24 Aorta descendente 23 Tronco de la arteria pulmonar de 23 mm de diámetro. Corazón de tamaño normal. Adelgazamiento de la pared de la región apical del VI, con imágenes lineales hipodensas en el subendocardio. Calcificaciones parietales de arterias coronarias y stent en la arteria DA. Linfonodos mediastínicos de tamaño normal. Superficies pleurales y pericardio sin alteraciones. Árbol traqueo-bronquial principal permeable. Pulmones sin imágenes de condensación. Nódulo sólido de 6 mm en el segmento basal posterior del LII (imagen 138) y nódulo de 6 mm en el segmento posterior del lóbulo superior derecho (imagen 93), de base pleural. Otros pequeños nódulos bilaterales menores de 4 mm. Leve enfisema paraseptal y centroacinar de predominio biapical. Esqueleto torácico sin lesiones. Pequeña hernia diafragmática posterior derecha con contenido adiposo.

Impresión diagnóstica:
Nódulos pulmonares bilaterales de naturaleza indeterminada. Ateromatosis aórtica y de arterias coronarias con stent en la DA. Secuela isquémica en la región apical del VI, Enfisema pulmonar.